Informe de TC de tórax

Hallazgos:
Árbol traqueo - bronquial principal permeable. Bronquiectasias y bronquioloectasias por tracción de distribución periférica, de predominio en lóbulos inferiores, mayor a izquierda, asociado a retículo intralobulillar periférico con gradiente apicobasal. No se observa panalización. Pequeñas calcificaciones dendriformes periféricas y basales bilaterales. Superficie pericárdica y pleural sin alteraciones. Corazón de tamaño normal. Ateromatosis coronaria. Aorta de calibre normal con múltiples placas calcificadas y calcificaciónes del anillo aórtico. Arteria pulmonar de calibre conservado. No se observa adenopatías mediastínicas mayores de 10 mm. Esqueleto torácico sin lesiones traumáticas ni infiltrativas evidentes. Cambios degenerativos disco vertebrales multisegmentarios. Aumento de volumen tiroideo. En las porciones visibles del abdomen se identifica nódulos corticales renales , posiblemente quísticos

Impresión:
Enfermedad pulmonar difusa con elementos de fibrosis, patrón de posible UIP. Ateromatosis aorto - coronaria. Bocio tiroideo.